Tomografía computada de tórax
Antecedentes clínicos: Obs neumonía asociada a ventilación mecánica.
Descripción de hallazgos: Traqueostomía. Cánula bien situado. Tráquea y bronquios permeables. Extenso enfisema pulmonar centrolobulillar y paraseptal mayor de las regiones medias y superiores. Tenue aumento atenuación en vidrio esmerilado bilateral. Focos de condensación en el segmento lateral del lóbulo medio, superior del lóbulo inferior derecho y en la regiones posteriores e inferiores de los lóbulos inferiores, estos últimos en relación a leve derrame pleural bilateral. Aorta torácica y arteria pulmonar de trayecto y calibre conservado. Placas de ateroma en la pared aórtica de arterias coronarias. Cambios post cirugía de revascularización miocárdica. Corazón aumentado de tamaño. No se observan adenopatías hiliares o mediastínicas. Linfonodos cervicales inferiores y axilares normales. Suturas metálicas esternales. Aumento de leve de la densidad mineral ósea.
Impresión: Enfisema pulmonar. Foco de condensación pulmonar bilaterales compatibles con neumonía. Leve derrame pleural bilateral. Cardiomegalia. Aterosclerosis aórtica y coronaria.